Informe de TC de tórax

Hallazgos:
Árbol traqueo-bronquial principal permeable. No se observa imágenes de condensación ni nódulos pulmonares sospechosos. Superficies pleurales y pericardio sin alteraciones. Corazón de tamaño normal. Grandes vasos mediastínicos de trayecto y calibre conservado. No se observa linfonodos mediastínicos aumentados de tamaño. Presencia de tejido tímico en mediastino anterior, sin nódulos. Persisten focos de esclerosis en los cuerpos vertebrales y en la octava costilla derecha, sugerentes de enostosis, sin cambios con respecto a examen previo. No se observa lesiones óseas destructivas.

Impresión diagnóstica:
Examen sin hallazgos de significado patológico específico.